TC de tórax

Hallazgos:
Leve artefacto de movimiento cardíaco, que degrada la calidad de imagen. Adecuado contraste de la arteria pulmonar y sus ramas principales. Defectos de llene centrales en ramas para el lóbulo medio y lóbulo inferior derecho, con extensión a ramas segmentarias y en ramas para los segmentos anterior del lóbulo superior derecho, anterior de lóbulo superior izquierdo y lingular compatibles con trombos. Tronco arterial pulmonar de calibre normal, mide 22 mm. Cámaras cardíacas de tamaño normal, con una relación VD/VI menor de 1. No se observa derrame pericárdico. Aorta torácica de calibre normal. Como variante anatómica, la arteria vertebral izquierda nace del arco aórtico. No se observa adenopatías mediastínicas. Pequeños linfonodos hiliares bilaterales de hasta 6 mm. Gran hernia hiatal, con ascenso de fondo gástrico y parte del cuerpo gástrico al tórax. Derrame pleural laminar izquierdo. Vía aérea principal permeable. Opacidades de relleno alveolar periféricas en el lóbulo inferior izquierdo, especialmente en el segmento basal posterior y en la língula. Atelectasias subsegmentarias bibasales. Pequeños focos de vidrio esmerilado subpleurales en el lóbulo superior derecho, lóbulo medio y lóbulo superior izquierdo. Tenue vidrio esmerilado peribroncovascular en lóbulo inferior derecho. Pequeño nódulo pulmonar subpleural de 4 mm en el segmento medial del lóbulo medio. Esqueleto torácico sin lesiones infiltrativas. Fractura por aplastamiento del cuerpo vertebral T7.

Impresión:
Tromboembolismo pulmonar bilateral de aspecto agudo según lo descrito, sin signos de sobrecarga ventricular derecha. Focos de condensación y vidrio esmerilado periféricos bilaterales, que pueden corresponder a áreas de infarto - hemorragia pulmonar. Derrame pleural laminar izquierdo. Hernia hiatal. Aplastamiento vertebral de T7.